Hallazgos: Vía aérea principal permeable. Bronquiectasias cilíndricas en el lóbulo superior izquierdo. No se observa focos de condensación. Enfermedad pulmonar difusa caracterizada por retículo intralobulillar periférico de predominio basal, asociado a algunas opacidades en vidrio esmerilado y bronquiolectasias por tracción. No se observa panal. No se identifica nódulos sospechosos. Superficie pleural lisa, sin derrame. Grandes vasos mediastínicos de calibre normal. Pequeñas calcificaciones parietales en la aorta descendente. Calcificación puntiforme mamaria izquierda. Corazón de tamaño normal, no se observa derrame pericárdico. Linfonodos mediastínicos menores de 10 mm. Discreta dilatación del esófago distal. No se observa lesiones óseas infiltrativas.
Impresión diagnóstica: Enfermedad pulmonar difusa con elementos de fibrosis, con patrón de posible UIP. Bronquiectasias en lóbulo superior izquierdo. Mínima dilatación esofágica.